Hallazgos: Signos de aumento de grosor del intersticio axial y periférico, asociado a imágenes de ocupación del espacio alveolar y áreas de vidrio esmerilado en ambos pulmones, de distribución preferentemente perihiliar y en los lóbulos superiores. Derrame pleural bilateral extenso asociado a fenómenos de atelectasia pasiva en ambos lóbulos inferiores. Cámaras cardíacas aumentadas de tamaño. Calcificaciones en arterias coronarias. Derrame pericárdico laminar. En ambos lóbulos superiores se observa discreta distorsión de la arquitectura pulmonar, asociada a las imágenes antes descritas de vidrio esmerilado y ocupación del espacio aéreo. También se observa discreta dilatación de estructuras bronquiales. Calcificaciones parietales aórticas.
Impresión diagnóstica: Las alteraciones descritas son compatibles con edema pulmonar, posiblemente en pulmón con daño previo.